TC de tórax
Hallazgos: Vía aérea principal permeable. No se observan focos de condensación. Algunos nódulos pulmonares bilaterales, el mayor de 6 mm en segmento posterior del LSD, sin cambios. No han aparecido nuevos nódulos sospechosos. Atelectasias subsegmentarias en língula y bibasales. Pericardio y superficie pleural sin alteraciones. No se observa derrame pleural. Grandes vasos mediastínicos de calibre conservado. Origen de la arteria vertebral izquierda del arco aórtico. Corazón de tamaño normal. Linfonodos mediastínicos de tamaño normal. Esqueleto torácico sin lesiones destructivas evidentes.
Impresión: Nódulos pulmonares bilaterales, sin cambios respecto a control de marzo del 2014.